INFORME DE TC DE TÓRAX

HALLAZGOS:
Tráquea y bronquios principales permeables. Pulmones adecuadamente insuflados, sin imágenes de condensación. Moderado enfisema centrolobulillar. Atelectasia cicatricial parcial del lóbulo medio y língula. No observo nódulos pulmonares sospechosos. Dilatación difusa del esófago torácico que muestra contenido hidroaéreo formando un nivel, en el contexto de gastrectomía previa. Glándula tiroides presenta un nódulo hipodenso en lóbulo derecho. Aorta y arteria pulmonar de calibre normales. Linfonodos mediastínicos de hasta 8 mm en región sub aórtica, no observo adenopatías. No observo lesiones óseas destructivas.

IMPRESIÓN DIAGNÓSTICA:
Moderado enfisema pulmonar. Dilatación postquirúrgica del esófago torácico.